Descripción de hallazgos: Vía aérea principal permeable. Engrosamiento bronquial difuso. Leve enfisema paraseptal. No se observa imágenes de condensación ni nódulos sospechosos. Pequeño nódulo calcificado de 3 mm (imagen 150) en el segmento superior del LID, benigno. No se observa derrame pleural. Corazón de tamaño normal. Ateromatosis de vasos coronarios. Pericardio difusamente engrosado hasta 6 mm, con múltiples calcificaciones, sin derrame. Grandes vasos mediastínicos de calibre normal. Ateromatosis cálcica aórtica. No se observa adenopatías. No se observa lesiones óseas de carácter infiltrativo. Fracturas antiguas del aspecto lateral del 6°, 7° y 8° arco costales derechos. Signos de daño hepático crónico. Pequeño granuloma calcificado de 3 mm en el lóbulo hepático derecho. Adenopatías en el hilio hepático hasta 10 mm.
Impresión: Engrosamiento y calcificaciones pericárdicas, hallazgo que puede estar en el contexto de pericarditis constrictiva. Ateromatosis aortocoronaria. Signos de daño hepático crónico.